HALLAZGOS:
Deformidad de la caja torácica por incurvación escoliótica de convexidad derecha, con barra de fijación en columna torácica que produce artefacto por endurecimiento del haz, lo que disminuye la calidad de la imagen. Adecuada opacificación de la arteria pulmonar y sus ramas. No se observan defectos de llene en el árbol arterial pulmonar compatibles con trombos. Tronco de la arteria pulmonar dilatado, mide 38 mm de diámetro. Cámaras cardiacas de tamaño conservado, con relación VD/VI < 1. Leve aumento de grosor de la pared del ventrículo derecho. No se observan linfonodos mediastínicos aumentados de tamaño. Leve derrame pleural derecho y laminar a izquierda. Pericardio sin alteraciones. Árbol traqueo-bronquial principal permeable. Patrón de atenuación en mosaico bilateral. Opacidad nodular focal mal definida de 22 mm en el segmento basal posterior del LID. Pequeña calcificación subpleural en el LID. Banda atelectásica basal derecha.

IMPRESIÓN DIAGNÓSTICA:
Examen sin evidencias de tromboembolismo pulmonar. Signos de hipertensión pulmonar. Opacidad nodular focal derecha de naturaleza indeterminada. Se sugiere controlar en 3 meses. Leve derrame pleural laminar bilateral.